Informe de TC de tórax
Antecedentes clínicos: Tos en estudio.
Hallazgos: Tráquea y bronquios permeables. No se observan focos de condensación ni nódulos mayores 5 mm. Superficies pleurales normales. Aorta torácica de trayecto y calibre conservado. Prótesis valvular aórtica. Cambios quirúrgicos en el mediastino anterior. No se observan colecciones ni gas. Electrodos de estimulación abandonados. Corazón de tamaño normal. Placas de calcio en la pared aórtica y arterias coronarias. Leve engrosamiento pericárdico. Linfonodos hiliares y mediastínicos de tamaño normal. Suturas metálicas esternales, sin signos de dehiscencia. Quistes renales.
Impresión: Cambios quirúrgicos en el mediastino. Prótesis valvular aórtica. Leve engrosamiento del pericardio.